INFORME DE TC DE TÓRAX

HALLAZGOS:
Traquea y bronquios principales permeables y de calibre normal. Bandas lineales de aspecto atelectásico en el lóbulo inferior derecho. Pequeño quiste pulmonar de 10 mm. en el lóbulo inferior derecho. No se observan nódulos ni masas pulmonares. Grandes vasos de calibre normal. Ateromatosis aórtica. Aumento de tamaño de la aurícula derecha. Ateromatosis de arterias coronarias. Linfonodo en la ventana aorto pulmonar levemente aumentado de tamaño, mide 10 mm. de diámetro. Glándulas suprarrenales normales. Fractura de clavícula izquierda antigua consolidada. Glándula tiroidea de aspecto heterogéneo.

IMPRESIÓN DIAGNÓSTICA:
Examen sin hallazgos sugerentes de neoplasia pulmonar.